Informe de TC de tórax
Hallazgos: Vía aérea principal permeable, con secreciones en la tráquea proximal. Dilataciones bronquiales cilíndricas de predominio basal bilaterales. No se observa focos de condensación ni nódulos de carácter sospechoso, tampoco derrame pleural. Banda atelectásica en el lóbulo medio. Pequeña hernia diafragmática posterior bilateral con contenido adiposo. Grandes vasos mediastínicos permeables y de calibre normal. Placas de ateroma parcialmente calcificadas parietales en la aorta, de superficie irregular en la aorta descendente. Corazón de tamaño normal. Calcificación en el plano valvular aórtico. Leve cantidad líquido pericárdico. No se observa adenopatías. Algunos linfonodos calcificados mediastínicos. Sin lesiones óseas agresivas. Tiroides pequeña, con un nódulo hipodenso de 9 mm en el lóbulo izquierdo.
Impresión: Bronquiectasias bilaterales. Ateromatosis aórtica, con placas de aspecto vulnerable en aorta descendente. Nódulo tiroideo izquierdo.